Informe de TC de tórax

Hallazgos:
Artefacto de movimiento, que degrada la calidad de la imagen. Árbol traqueo bronquial principal permeable. Zonas parchadas de vidrio esmerilado de predominio periférico en lóbulos superiores y lóbulo medio. Derrame pleural bilateral leve, asociado a fenómenos atelectásicos parciales de los lóbulos inferiores. No se identifican nódulos sospechosos. Corazón de tamaño normal. Grandes vasos mediastínicos de trayecto conservado. No se observan linfonodos mayores a 10 mm. Imagenes paravertebrales tubulares dem aspecto vascular, que pudieran corresponder a várices esofágicas, en este estudio no contrastado. No se observan lesiones óseas destructivas en estas proyecciones.

Impresión diagnóstica:
Focos de vidrio esmeriladado en la distribución antes descrita, inespecíficos, pueden estar dentro del contexto de un cuadro inflamatorio-infeccioso. Derrame pleural bilateral leve asociado a fenómenos atelectásicos parciales de los lóbulos inferiores.